Informe de TC de tórax
Hallazgos: Árbol tráqueo bronquial principal permeable. Persisten las imágenes de engrosamiento intersticial asociado a un patrón reticular de distribución periférica, de predominio basal, asociado a algunas bronquiolectasias por tracción. Se observa discreto aumento de las áreas de panalización en los lóbulos inferiores y disminución de los focos de vidrio esmerilado respecto a examen de 14/04/2014. Mínimo enfisema paraseptal en lóbulos superiores. No se observan focos de condensación. Nódulos calcificados en lóbulo inferior derecho, benignos. Superficies pleurales y pericardio sin alteraciones. Corazón de tamaño normal. Ateromatosis cálcica coronaria. Grandes vasos mediastínicos de trayecto y calibre normales. El tronco de la arteria pulmonar mide 30 mm. Calcificaciones marginales de la aorta torácica y a nivel de la arteria innominada. No se observan linfonodos mediastínicos aumentados de tamaño. Esqueleto torácico sin lesiones destructivas evidentes. Espondilosis multisegmentaria dorsal. Pequeña hernia hiatal por deslizamiento.
Impresión diagnóstica: Control de enfermedad pulmonar difusa, con discreto aumento del compromiso fibrótico en ambas bases pulmonares. Ateromatosis aortocoronaria y de troncos supraaórticos.